TC de tórax
Hallazgos: Árbol traqueo-bronquial principal permeable, con algunas secreciones adosadas. Leve engrosamiento peribronquial. El parénquima pulmonar se presenta parcialmente insuflado, con alteración de la arquitectura caracterizado por fino retículo subpleural, más evidente hacia las bases, asociado a algunas bronquiolectasias por tracción. No se observa panal. No se identifican nódulos sospechosos, algunos granulomas calcificados, el de mayor tamaño de 5 mm en el segmento superior del lóbulo inferior izquierdo. No se observa derrame pleural. Corazón levemente aumentado de tamaño, de forma global. Calcificaciones coronarias. Incipiente esclerosis cálcica de la válvula aórtica. Grandes vasos mediastínicos de trayecto y calibre normales. Placas ateromatosas calcificadas en aorta y vasos supraaórticos. No se observan linfonodos mediastínicos aumentados de tamaño. Esqueleto torácico sin evidencia de lesiones destructivas. Cambios degenerativos multisegmentarios.
Impresión: Examen sin evidencias de diseminación de primario conocido en el tórax. Enfermedad pulmonar difusa con elementos de fibrosis. Ateromatosis aortocoronaria y de vasos supraaórticos.